Informe de TC de tórax

Hallazgos:
Tráquea y bronquios permeables. Cambios cicatriciales en los lóbulos superiores. Enfisema pulmonar centrolobulillar en las regiones superiores En ambos lóbulos inferiores y lóbulo medio, mayor en la base izquierda se observa formaciones quísticas que se relacionan con el árbol bronquial, sin evidente comunicación con este. Nódulo de 9 mm en el segmento basal anteromedial del lóbulo inferior izquierdo. Superficies pleurales normales. Grandes vasos de trayecto y calibre normal. Placas de ateroma calcificadas en aorta y en arterias coronarias. Corazón aumentado de tamaño a expensas del ventrículo izquierdo. Prótesis valvular aórtica. Linfonodos mediastínicos sin alteraciones. Suturas metálicas esternales.

Impresión:
Enfisema pulmonar y bulas basales. Nódulo pulmonar basal izquierdo de naturaleza indeterminada. Ateroesclerosis aórtica y de arterias coronarias.